TOMOGRAFÍA COMPUTADA DE TÓRAX
ANTECEDENTES: Neoplasia esofágica. Etapificación.
DESCRIPCIÓN DE HALLAZGOS: Tráquea y bronquios principales permeables. Contenido en el bronquio fuente izquierdo que se proyecta hacia bronquios de la língula y lóbulo inferior izquierdo. Los bronquios del lóbulo inferior izquierdo se observan casi completamente ocupados por contenido, lo que se asocia a numerosos opacidades nodulares centrales, periféricas y escaso relleno alveolar. En el lóbulo inferior derecho se observa algunas opacidades lineales y peribronquiales escasas al igual que en el lóbulo superior, segmento posterior y ápico posterior izquierdo. Opacidades con atenuación en vidrio esmerilado en el segmento superior del lóbulo inferior izquierdo. Enfisema pulmonar centrolobulillar mayor en la regiones medias y superiores. No se identifican nódulos sospechosos de lesiones secundarias en el parénquima. Superficies pleurales sin engrosamiento derrame. Aorta torácica de trayecto y calibre conservado. Placas de ateroma principalmente en el cayado y aorta descendente. El tronco de la arteria pulmonar levemente aumentada de calibre, mide 31 mm. Corazón de tamaño normal. Leve cantidad líquido pericárdico. Adenopatías mediastínicas, hiliares de predominio izquierdo y periesofágicas, de hasta 17 mm de diámetro. Engrosamiento concéntrico del esófago en el tercio medio de 8,5 cm de longitud de aproximadamente. La pared del esófago contacta con en el bronquio fuente izquierdo, sin signos sugerentes de invasión. Leve dilatación esofágica proximal. Sonda enteral avanzada al abdomen. Linfonodos cervicales inferiores de tamaño normal. Estructura ósea sin lesiones destructivas o infiltrativas. Fractura costales izquierdas antiguas.
IMPRESIÓN DIAGNÓSTICA: Engrosamiento parietal concéntrico del esófago en el tercio medio concordante con el antecedente neoplásico. Adenopatías periesofágicas, hiliares y mediastínicas. Nódulos centrolobulillares, peribronquiales y ocupación bronquial, mayor en el lóbulo inferior izquierdo, que impresiona secundario a fenómenos de aspiración con reacción inflamatoria asociada. Enfisema pulmonar.